Tomografía computada de tórax

Descripción de hallazgos:
Árbol tráqueo-bronquial principal permeable. Grandes vasos mediastínicos de trayecto y calibre normal. Pulmones bien insuflados, sin imágenes de condensación. Presenta nódulos pulmonares sólidos: De 3 mm en segmento apical de LSD. De 3 mm en segmento basal anterior del LID Dos nódulos de 4 mm y uno de 6 mm de diámetro en segmento basal lateral LID. De 6 mm en segmento basal lateral del LII. No se observa derrame pleural. No se observa linfonodos mediastínicos aumentados de tamaño. Corazón de tamaño normal. Fractura por estallido de cuerpo vertebral T11. Múltiples fracturas costales bilaterales en distintas etapas de consolidación.

Impresión:
Fractura cuerpo vertebral de T11. Múltiples fracturas costales. Nódulos pulmonares de naturaleza indeterminada.